TC DE TÓRAX

HALLAZGOS:
Tráquea y bronquios principales permeables. Granuloma calcificado en el lóbulo superior izquierdo. No se observan otras imágenes nodulares pulmonares. No se observa derrame pleural. Grandes vasos de configuración y calibre normal. Placas ateromatosas calcificadas en aorta y arterias coronarias. Corazón de tamaño conservado. Linfonodos hiliares y mediastínicos de tamaño normal.

IMPRESIÓN:
Sin evidencias de extensión intratorácica de su enfermedad de base.